TC de tórax
Antecedentes clínicos: Linfoma no diagnosticado.
Descripción de hallazgos: Vía aérea central principal permeable. No identifico nódulos pulmonares de aspecto sospechoso ni focos de condensación. Corazón de tamaño normal. Superficies pleurales y pericardio sin alteraciones. Grandes vasos mediastínicos de calibre conservado. Linfonodos mediastínicos menores de 10 mm. Tejido tímico en mediastino anterior. Esqueleto torácico sin lesiones agresivas.
Impresión: Estudio sin hallazgos patológicos.